Informe de TC de tórax

Descripción de hallazgos:
Tráquea, vía aérea central permeables, de calibre normal. Parénquima pulmonar bien expandido, sin opacidades en vidrio esmerilado, otras alteraciones intersticiales. Nódulos de 3 mm en lóbulo superior izquierdo (imagen 22, 44). Corazón y vasos mediastino de calibre y trayecto conservado, linfonodos visibles en el mediastino de tamaño inferior a 10 mm. Grandes vasos mediastínicos de calibre conservado. Superficies pleurales, pericardio sin alteraciones.

Impresión:
Sin evidencia morfológica de enfermedad pulmonar intersticial. Pequeños nódulos pulmonares, probablemente benignos.